Informe de TC de tórax
Descripción de hallazgos: Árbol traqueo bronquial y bronquios principales permeables. Múltiples nódulos pulmonares bilaterales con densidad de partes blandas, a lo menos 10 a derecha y 8 a izquierda. El nódulo de mayor tamaño se encuentra en el segmento apical del lóbulo inferior derecho, de aspecto lobulado, y mide hasta 17 mm. El segundo nódulo de mayor tamaño se encuentra en el segmento basal posterior del lóbulo inferior derecho y mide hasta 11 mm. No se observan focos de condensación. Superficies pleurales y pericárdicas sin alteraciones. Corazón de tamaño normal. Grandes vasos mediastínicos de calibre y trayecto normales. No se observan linfonodos mediastínicos mayores de 10 mm de diámetro menor. No se observan lesiones traumáticas en las porciones visibles del esqueleto torácico. Incidentalmente se observa múltiples lesiones focales hepáticas.
Impresión diagnóstica: Compatible con enfermedad neoplásica diseminada, con implantes pulmonares y hepáticos.